Antecedentes:
Disección aórtica tipo B el año 2015. Control.

Descripción de hallazgos:
Aorta ascendente y cayado aórtico de calibres normales y permeables. Disección aórtica distal al nacimiento de la subclavia izquierda hasta la aorta infrarrenal. En el cayado la aorta mide hasta mide 36 mm al igual que en estudio previo (el año 2015 medía 35 mm a este nivel). Aorta descendente proximal 32 x 25 mm y aorta descendente distal 33 x 26 mm, también sin variaciones. Troncos supraaórticos permeables de calibre conservado, sin signos de disección. Arteria pulmonar aumentada de calibre, mide 31 mm. Corazón de tamaño normal. Linfonodos hiliares mediastínicos sin alteraciones. Tráquea y bronquios permeables. No se observan focos de condensación o nódulos mayores de 5 mm. Nódulo pulmonar basal derecho adyacente a la superficie diafragmática sin variaciones en los controles. No se observa derrame pleural. Superficies óseas sin lesiones.

Impresión diagnóstica:
Control disección aórtica tipo B sin cambios significativos.